Informe de TC de tórax

Hallazgos:
Vía aérea central permeable. No se observa focos de condensación ni nódulos sospechosos. Pequeños nódulos subpleurales y pericisural a derecha sugerentes de linfonodos intrapulmonares. Superficies pleurales sin alteraciones. Corazón de tamaño normal. Calcificaciones coronarias. Pericardio fino. Grandes vasos mediastínicos de trayecto y calibre normal. Placas calcificadas aórticas y supraaórticas. Lesión nodular paratraqueal inferior derecha, de bordes lobulados y bien delimitados que mide 28 x 24 x 17 mm en los ejes cefalocaudal, transverso y anteroposterior respectivamente, de 10 UH. No se observa linfonodos mayores de 10 mm. Esqueleto torácico sin lesiones de aspecto agresivo. Material de osteosíntesis humeral derecho. Múltiples fracturas costales bilaterales levemente desplazadas consolidadas bilaterales y algunas a izquierda con consolidación en evolución.

Impresión diagnóstica:
Sin evidencia de derrame pleural. Lesión nodular paratraqueal inferior derecha parcialmente caracterizable en este estudio sin contraste. Dentro de las posibilidades considerar quiste broncogénico. Ateromatosis aortocoronaria y supraaórtica. Múltiples fracturas costales bilaterales de distintos estadios de evolución.